Descripción de hallazgos: Examen técnicamente adecuado, con buena opacificación de la arteria pulmonar y sus ramas. No se observan defectos de llene en el árbol arterial pulmonar compatibles con trombos. Tronco de la arteria pulmonar de 26 mm de diámetro. Cámaras cardiacas de tamaño conservado, con relación VD/VI < 1. Grandes vasos mediastínicos sin alteraciones. Ateromatosis parcialmente calcificada. Destaca placa irregular en arco aórtico distal. Traquea y bronquios principales permeables. Pulmones poco insuflados. Condensación atelectásica de gran parte del lóbulo inferior izquierdo. Numerosos linfonodos mediastínicos, menores a 10 mm, estables Derrame pleural izquierdo sin evidenciar signos de loculación.No se identifica realces nodulares en el plano pleural. Estabilidad de los ganglios del espacio epipericárdico izquierdo . Signos de DHC e hipertensión portal.
Impresión: Examen sin evidencias de tromboembolismo pulmonar. Condensación atelectásica del lobulo inferior izquierdo. Derrame pleural izquierdo.